TC de tórax

Descripción de hallazgos:
Árbol traqueobronquial principal permeable. Cicatrices parenquimatosas del LSI, sin cambios. Granulomas calcificados de LSI y segmento basal posterior del LII. Leve enfisema paraseptal y centrolobulillar. No se observan focos de condensación ni nódulos sospechosos. Superficies pleurales normales y pericardio normal. Corazón de tamaño normal. Grandes vasos mediastínicos de trayecto y calibre normales. Placas calcificadas en aorta y arteria subclavia izquierda. Reservorio en zona pectoral derecha con extremo distal del catéter en vena cava superior. Linfonodos hiliares y mediastínicos de tamaño normal, algunos parcialmente calcificados. Estructura ósea sin lesiones de aspecto destructivo o infiltrativo.

Impresión diagnóstica:
Examen sin hallazgos sugerentes de diseminación torácica. Ateromatosis cálcica aortica.